Hallazgos: Árbol tráqueo-bronquial principal permeable. Grandes vasos mediastínicos de trayecto y calibre normal. Pulmones bien insuflados, con un nódulo sólido de 18 mm, de bordes irregulares en segmento apical del LSD, con una calcificación en un bronquio adyacente, que presenta leve retracción de la pleura mediastínica y aumento del tejido adiposo en estas zonas. La relación de su mayor-menor diámetro es de 2. Nódulo de 4 mm en segmento posterior de LSD. Múltiples nódulos sólidos en segmento basal del LID el mayor de ellos mide hasta 5 mm. Dos nódulos sólidos en segmento basal posterior del LII el mayor de ellos mide hasta 6 mm. Opacidad lineal en LII de aspecto atelectásico. No se observa derrame pleural. Ganglio mediastínico paratraqueal derecho calcificado. Corazón de tamaño normal. Placas de ateroma calcificada en arco aórtico. Cambios degenerativos columna dorsal. Pequeña hernia hiatal.
Impresión diagnóstica: Nódulo sólido en segmento apical del LSD que si bien puede corresponder a una cicatriz, no es posible descartar una lesión neoplásica. Se sugiere considerar evaluar con PET/CT o eventualmente controlar en 3 meses. Numerosos nódulos sólidos pequeños bilaterales de aspecto indeterminado. Ateromatosis aórtica. Ganglio paratraqueal derecho calcificado.